Informe de TC de tórax
Hallazgos: Examen técnicamente adecuado, con buena opacificación de la arteria pulmonar y sus ramas. No se observan defectos de llene en el árbol arterial pulmonar compatibles con trombos. Tronco de la arteria pulmonar de 26 mm de diámetro. Ventrículo derecho aumentado de volumen, con relación VD/VI > 1. No se observa derrame pericárdico significativos. Grandes vasos mediastínicos sin alteraciones. Linfonodo de 10 mm en ventana aortopulmonar, resto menores a 10 mm. Superficies pleurales sin alteraciones. Árbol traqueo-bronquial principal permeable. Los focos de vidrio esmerilado de los lóbulos superiores han evolucionado a condensación y mayor extensión. En los lóbulos inferiores predominan las condensaciones con leve menor extensión y similar distribución. El compromiso es de un 40% aprox. del parénquima. No han aparecido otras opacidades pulmonares. Bandas subpleurales en segmentos basales de lóbulos inferiores. Espondilosis dorsal.
Impresión: Examen sin evidencias de tromboembolismo pulmonar. Extenso compromiso pulmonar con evolución a condensación como patrón predominante.